Hallazgos: Árbol traqueo-bronquial principal permeable. Pequeño traqueocele posterolateral derecho. Pulmones sin focos de condensación ni nódulos sospechosos. Fino retículo intralobulillar bilateral subpleural y periférico, con discreto gradiente ápico basal y diminución de volumen. Se asocia a bronquiectasias y bronquiolectasias por tracción, con tenue vidrio esmerilado de similar distribución. No se observa panalización. No se identifica derrame pleural. Corazón de tamaño normal. Pericardio sin alteraciones. Calcificaciones coronarias. Grandes vasos mediastínicos de trayecto y calibre normales. Tronco de la arteria pulmonar mide 25 mm. Placas ateromatosas parcialmente calcificadas en aorta y vasos supraaórticos. No se observan linfonodos mediastínicos aumentados de tamaño. Esqueleto torácico sin lesiones traumáticas ni destructivas. Cambios degenerativos multisegmentarios en columna. Calcificaciones mamarias bilaterales. Pequeña hernia hiatal por deslizamiento.
Impresión: Signos de enfermedad pulmonar difusa con elementos de fibrosis, con patrón de probable UIP, en el contexto de colagenopatía conocida. Ateromatosis aortocoronaria y de vasos supraaórticos. Hernia hiatal.